Hallazgos: Árbol traqueo-bronquial principal permeable. Pulmón izquierdo hipoinsuflado. Se observa imágenes bronquielectasias por traccion asociados a reticulado sin una claro gradiente. Bandas atelectasicas bilaterales de aspecto secuelar mayor a izquierda. En ápice izquierdo en relación a cisura mayor presenta imagen especiculada de 17 mm que impresiona de aspecto secuelar. Engrosamiento pleurales bilaterales, mas difuso en la zona apical izquierda Engrosamiento pleural focal - nodular con calcificaciones en segmento superior del inferior derecho. Placas pleurales bilaterales calcificas con compromiso de pleura diafragmatica , de predominio izquierdo Superficies pericardio sin alteraciones. Corazón de tamaño normal. Tronco de arteria pulmonar mide 33 mm Extensa ateromatosis y elongacion aortica No se observan linfonodos mediastínicos aumentados de tamaño.
Impresión diagnóstica: Ateromatosis aorticas Cambios de tipo secuelar en campo pulmonar izquierdo Bandas atelectasicas secuelares bilaterales